Tomografía computada de tórax

Hallazgos:
Tráquea y bronquios principales permeables. Pequeño nódulo de 2 mm en el segmento anterior del lóbulo superior derecho. Nódulo de 2 mm en el segmento ápico-posterior. Nódulo de 4 mm en el segmento posterior del lóbulo inferior izquierdo. Bula aislada de 2,9 cm en el lóbulo medio. No se observan focos de condensación ni masas pulmonares. Grandes vasos de calibre y configuración normal. Ateromatosis aórtica. Corazón de tamaño normal. No se observan linfonodos hiliares o mediastínicos aumentados de tamaño. Formación nodular de 13 x 2,2 cm en la base del hemitórax izquierdo adyacente al mediastino con densidad en rango adiposo, con aspecto de un lipoma. Nódulos tiroideos, de 8 mm a derecha y 11 mm a izquierda.

Impresión diagnóstica:
Pequeños nódulos pulmonares, de aspecto tomográfico indeterminado. Bula aislada en el lóbulo medio. Ateromatosis aórtica. Lipoma basal posterior izquierdo. Nódulos tiroideos.